TC DE TÓRAX
HALLAZGOS: Tráquea y vía aérea central de calibre normal, permeables. Pulmones expandidos, sin imágenes de condensación o nódulos sospechosos. Persiste opacidad triangular subpleural en el lóbulo medio, sin cambios. Superficies pleurales normales. No observo derrame pericárdico. Reservorio de quimoterapia en pared torácica superior a izquierda, con extremo distal de catéter en vena cava superior. Grandes vasos mediastínicos y corazón sin hallazgos patológicos.
IMPRESIÓN DIAGNÓSTICA: Sin evidencias de diseminación torácica.